Informe de TC de tórax

Descripción de hallazgos:
Se logra adecuado contraste a nivel de arteria pulmonar y ramas segmentarias. No se observan defectos de llene sugerentes de trombos. Arteria pulmonar a nivel de la bifurcación de calibre normal. Cámaras cardiacas de tamaño normal, sin desviación de septo y con relación VD/VI menor a 1. Grandes vasos mediastínicos de trayecto y calibre normal. Superficie pericárdica sin alteraciones. Árbol tráqueo-bronquial principal permeable. Engrosamiento de las paredes bronquiales y bronquiolares. Múltiples nódulos y micronódulos parenquimatosos centrolobulillares y principalmente de distribución linfática en relación a la cisuras. Engrosamiento interlobulillar en ambos ápices. Nódulo de aspecto mixto espiculado en el segmento apical del LSD, de 11 mm. No hay focos de condensación. Moderado derrame pleural bilateral asociado a atelectasias pasivas adyacentes. Adenopatías hiliares bilaterales, paratraqueales y prevasculares. Extensas lesiones infiltrativas del esqueleto óseo de la columna dorsal , costal, húmero y escápulas. Nódulo tiroideo derecho de 9 mm. Reservorio de QMT en la región pectoral derecha. Cambios post quirúrgicos en la mama izquierda. Múltiples lesiones hepáticas infiltrativas.

Impresión diagnóstica:
Examen sin evidencia de tromboembolismo pulmonar. Patrón pulmonar micronodular al azar, compatible con diseminación miliar de su primario conocido. Extenso compromiso metastásico del esqueleto óseo asociado a adenopatías hiliares-mediastínicas e implantes secundarios hepáticos. Moderado derrame pleural bilateral.